Hallazgos: Árbol traqueo-bronquial principal permeable. No se observa focos de condensación ni nódulos sospechosos. Corazón de tamaño normal, el esternón impronta la cara anterior de las cámaras derechas. Grandes vasos mediastínicos de calibre y trayecto conservado. No se observa linfonodos mediastínicos mayores a 10 mm. Pectus excavatum con índice de Haller de 3.6, medido a la altura de el tercio distal del cuerpo del esternón. Inclinación esternal de 12,9° respecto de la horizontal, con inclinación esternal hacia la derecha.
Impresión: Pectus excavatum severo.